Tomografía computada de tórax
Hallazgos: Foco pequeño de engrosamiento septal del parénquima pulmonar en el segmento lateral del lóbulo medio, y además un pequeño nódulo de 5 mm. No observo otros nódulos sospechosos, ni compromiso intersticial alejado. Extenso compromiso de aspecto inflamatorio de la mama derecha, tejido subcutáneo y plano dérmico. No hay adenopatías mediastínicas. Corazón y vasos del mediastino de calibre normal.
Impresión: Foco de engrosamiento septal del lóbulo medio, pueden traducir cambios actínicos un foco de linfangitis inicial, se sugiere comparar con estudios previos. Pequeño nódulo pulmonar indeterminado. Cambios inflamatorios de mama derecha, con compromiso cutáneo.